Hallazgos: Se obtiene contraste adecuado de la arteria pulmonar y sus ramas, hasta nivel segmentario. El tronco de la arteria pulmonar se observa de calibre normal. No se observa defectos de llene sugerentes de trombo. Cámaras cardíacas de tamaño normal, Relación VD/VI menor a 1. Calcificaciones en arterias coronarias. Placas calcificadas en el arco aortico. Árbol tráqueo-bronquial principal permeable. Finas bandas atelectasicas en los lobulos inferiores.
Impresión: Examen negativo para tromboembolismo pulmonar. Ateromatosis calcica aortica y coronaria.